TC DE TÓRAX
DESCRIPCIÓN DE HALLAZGOS: Tráquea y bronquios fuentes permeables. No se observa focos de condensación. Múltiples nódulos pulmonares bilaterales sólidos de distribución aleatoria, de contornos lobulados, de distintos tamaños, que varían entre 1 mm y una masa de 47 mm en el segmento superior del lóbulo inferior izquierdo, que invade las estructuras broncovasculares a este nivel. Trazas de enfisema centrolobulillar. No se observa derrame pleural. Grandes vasos mediastínicos de calibre normal. Placas de ateroma no calcificadas en aorta descendente. Calcificaciones en la raíz aórtica. Corazón de tamaño normal. Leve cantidad líquido pericárdico. Linfonodo paracardíaco derecho de 11 mm. No se observa otros linfonodos mediastínicos mayores de 10 mm. Algunas imágenes hipodensas en cuerpos vertebrales dorsales y lumbares superiores, algunas comprometen la cortical interna. Leve disminución de altura anterior de cuerpos vertebrales dorsales medios, de aspecto degenerativo.
IMPRESIÓN: Nódulos pulmonares bilaterales compatibles con implantes secundarios. Imágenes hipodensas en cuerpos vertebrales, inespecíficas. Adenopatía paracardíaca derecha.